Tomografía computada de tórax

Hallazgos:
Árbol tráqueo-bronquial principal permeable. Grandes vasos mediastínicos de trayecto y calibre normal. Calcificaciones parietales en aorta descendente y arterias coronarias. Se observa condensación mal definida con broncograma aéreo, asociada a atenuación en vidrio esmerilado que compromete el segmento apical y posterior del lóbulo superior derecho y segmento lateral del lóbulo medio. Nódulo de borde bien definido calcificado de 6 mm de diámetro mayor en el LSI. Adenopatías mediastínicas paratraqueales inferiores derechas, hiliares derechas y subcarinales de borde bien definidos y homogéneas, la mayor de 12 mm.de diámetro menor. No se observa derrame pleural. Corazón de tamaño normal. Glándulas suprarrenales normales. No se observan lesiones óseas.

Impresión diagnóstica:
Condensación en el lóbulo superior y medio de aspecto inflamatorio-infeccioso. Adenopatías mediastínicas e hiliares derechas, con mayor probabilidad reactivas.